Hallazgos:
Árbol traqueo-bronquial principal permeable. Persiste una banda fibrosa retráctil anterior en el segmento anterior del LSD y lóbulo medio, posiblemente en el contexto de secuela actínica, sin cambios respecto a examen previo. Nódulos pulmonares observados en examen previo, sin cambios. No se observa derrame pleural. Corazón de tamaño normal. Pericardio sin alteraciones. Grandes vasos mediastínicos de trayecto y calibre normales. Arteria pulmoanr mide 34 mm. No se observan linfonodos mediastínicos aumentados de tamaño. Esqueleto torácico sin lesiones sospechosas, fracturas costales consolidadas y fusión de 4º y 5º arcos posteriores a derecha.

Impresión diagnóstica:
Nódulos pulmonares de naturaleza indeterminada, sin cambios respecto a examen previo. Banda fibrosa retráctil en pulmón derecho, posiblemente en el contexto de secuela actínica. Signos de hipertensión pulmonar.